Informe de TC de tórax
Descripción de hallazgos: Tráquea y bronquios principales permeables. Engrosamiento bronquial difuso. Engrosamiento pleuroparenquimatoso y algunas pequeñas imágenes de condensación periférica de predominio en región apical de ambos lóbulos superiores, asociados a bronquiolectasias y bronquiectasias por tracción que determinan distorsión de la arquitectura del parénquima adyacente. Retículo intralobulillar bilateral de predominio subpleural y basal, asociado a bronquiectasias y bronquiolectasias por tracción, algo mayor a izquierda. Algunas áreas de panalización focal en bases. No se observan nódulos sospechosos. Nódulo calcificado en lóbulo inferior derecho. No se observa derrame pleural ni pericárdico. Grandes vasos mediastínicos de calibre y trayecto conservados. Placas calcificadas en aorta y arteria subclavia izquierda. Corazón de tamaño conservado. Calcificaciones en vasos coronarios. Adenopatías subaórtica, hiliares derecha e izquierda y cervicales inferiores bilaterales de hasta 10 mm. Linfonodos calcificados mediastínicos paratraqueales, subcarinales e hiliares derechos y uno cervical inferior. Esqueleto torácico sin lesiones de aspecto infiltrativo ni destructiva evidentes. Cambios degenerativos en columna dorsal.
Impresión: Signos de enfermedad pulmonar difusa con patrón de neumonía intersticial usual (UIP). Cambios descritos en regiones apicales puede sugerir una fibroelastosis pleuropulmonar asociada. Ateromatosis aorto-coronaria y de vasos supraaórticos